Descripción de hallazgos: Árbol tráqueo-bronquial principal permeable. Grandes vasos mediastínicos de trayecto y calibre normal. Pulmones bien insuflados, sin sombras de condensación ni nódulos. No se observa derrame pleural. No se observa linfonodos mediastínicos aumentados de tamaño. Corazón de tamaño normal. Imagen sugerente de engrosamiento parietal del esófago distal sin variaciones
Impresión: Examen sin evidencias de extensión intratorácica de su enfermedad de base